Informe de TC de tórax
Hallazgos: Adecuado contraste de arteria pulmonar en tronco y ramas segmentarias. No se observan defectos de llene sugerentes de trombos de aspecto reciente. Aumento de calibre del tronco de la arteria pulmonar mide 40 mm a nivel de la bifurcación. También se observa dilatación de las ramas principales derecha e izquierda, que miden 36 mm y 34 mm respectivamente, ramas lobares y segmentarias. Corazón aumentado de tamaño conservado. Signos de hipertrofia ventricular derecha determinado por engrosamiento parietal y del trabeculado. Relación VD/VI menor de 1. Leve aumento de calibre de las arterias intercostales. Arbol tráqueo-bronquial principal permeable. Secreciones en tráquea. Aorta de trayecto y calibre normal. Placas calcificadas en aorta y arteria subclavia izquierda. No se observan imágenes de condensación ni nódulos mayores de 5 mm. Tenue patrón en mosaico y opacidades nodulares centrolobulillares. Pericardio sin alteraciones. No se observa derrame pleural. No se observa linfonodos mediastínicos aumentados de tamaño. Esqueleto torácico sin lesiones infiltrativas ni destructivas. Signos daño hepático crónico como hallazgo incidental.
Impresión diagnóstica: Aumento de calibre de la arteria pulmonar e hipertrofia ventricular derecha compatible con hipertensión pulmonar. Ateromatosis aórtica y arteria subclavia izquierda.